TC de tórax

Descripción de hallazgos:
Árbol traqueo-bronquial principal permeable. Múltiples nódulos centrolobulillares, con patrón de "árbol en brote", asociados a engrosamiento de las paredes bronquiales e impactaciones mucosas de la vía aérea distal, que compromete ambos lóbulos superiores, mayor a derecha. Otras pequeñas imágenes similares en el lóbulo inferior izquierdo. Esto se acompaña de focos de condensación periféricos en los segmentos anterior de los lóbulos superiores y algunas opacidades en vidrio esmerilado. Nódulos pulmonares sólidos bilaterales, el de mayor tamaño de 9 mm en el segmento lateral del lóbulo medio. Enfisema centrolobulillar bilateral leve. Tenue retículo bibasal asociado a escasas bronquiolectasias por tracción. Superficies pleurales y pericardio sin alteraciones. Corazón de tamaño normal. Calcificaciones en arterias coronarias. Grandes vasos mediastínicos de trayecto y calibre normales. Ateromatosis aortica. Linfonodos mediastínicos e hiliares bilaterales de hasta 11 mm a nivel subaórtico. Esqueleto torácico sin lesiones traumáticas ni infiltrativas evidentes.

Impresión:
Focos de condensación y nódulos centrolobulillares bilaterales compatibles con compromiso inflamatorio- infeccioso. Pequeñas adenopatías hiliares y mediastínicas, pudieran ser de origen reactivo. Nódulos sólidos pulmonares bilaterales de naturaleza indeterminada. Escasos cambios fibróticos pulmonares bibasales. Leve enfisema pulmonar. Ateromatosis aortocoronaria.